Tomografía computada de tórax
Descripción de hallazgos: Se logra adecuado contraste a nivel de arteria pulmonar y ramas segmentarias. No se observan defectos de llene sugerentes de trombos. Arteria pulmonar a nivel de la bifurcación mide 31mm Ateromatosis cálcica aórtica coronaria. Aumento de volumen de auricular derecha, asociada a cardiomegalia sin desviación de septo y con relación VD/VI menor a 1. Árbol tráqueo-bronquial principal permeable. Pulmones con patrón de atenuacion en mosaico con áreas en vidrio esmerilado, zonas de atenuación normal y áreas de mayor transparencia. Aumento de grosor del intersticio axial peribroncovascular y septos interlobulillares engrosados de predominio en lobulos superiores. Bronquioloectasias por tracción en segmentos basales de ambos lóbulos inferiores y en el segmento lingular inferior que indican desarrollo de fibrosis. Areas de atenuación centrolobulillar perifericas en ambos pulmones. En el vértice del segmento apical del lóbulo superior derecho se observa una opacidad nodular con densidad mixta de aproximadamente 22 mm de diámetro en el eje mayor, se compara con TC de mayo del 2011, sin variaciones significativas. En el vértice pulmonar izquierdo se observa una imagen de similar tamaño, de aproximadamente 11 mm de diámetro. Nódulos pulmonares en LSD y LII menores a 8 mm de diámetro de aspecto indeterminado. Derrame pleural laminar basal izquierdo. Adenopatías mediastínicas, la mayor mide 14 mm de diámetro menor, adyacente al cayado aórtico.
Impresión: Examen negativa para tromboembolismo pulmonar. Enfermedad pulmonar difusa con escaso desarrollo de fibrosis en las bases. Los septos engrosados podrían indicar congestion pulmonar sobreagregada a su enfermedad cronica. Adenopatías mediastínicas. Nódulos pulmonares de aspecto indeterminado. Dilatación del tronco de la arteria pulmonar, hallazgo de bajo valor predictivo para hipertensión pulmonar en presencia de enfermedad pulmonar difusa.